TC de tórax

Hallazgos:
Examen técnicamente adecuado, con buena opacificación de la arteria pulmonar y sus ramas. Imagen endoluminal hipodensa dentro de la rama de la vena pulmonar para el segmento basal posterior derecho. Tronco de la arteria pulmonar de 25.6 mm de diámetro. Cámaras cardiacas de tamaño conservado, con relación VD/VI < 1. Grandes vasos mediastínicos sin cambios respecto estudio previo No se observan linfonodos mediastínicos aumentados de tamaño. No se observa derrame pleural ni pericárdico. Árbol traqueo-bronquial principal permeable. Bronquiectasias varicosas basales posteriores derechas. Pulmones hipoinsuflados sin imágenes de condensación ni nódulos sospechosos. Cambios de aspecto fibrótico en ambos pulmones, con quistes subpleurales de segmentos superiores y con engrosamiento intersticial subpleural de los lóbulos inferiores. Bronquiectasias tubulares bibasales. Megaesófago con contenido alimentario. Esqueleto torácico sin lesiones.

Impresión:
Tromboembolismo pulmonar de vena del segmento basal posterior derecho, de aspecto agudo. Enfermedad intersticial con elementos de fibrosis, sin panalización, sin cambios respecto estudio previo.